Descripción de hallazgos: Árbol traqueo-bronquial principal permeable. Tubo traqueal bien posicionado. Pulmones poco insuflados. Han aparecido condensaciones - atelectasias en prácticamente la totalidad del lóbulo inferior izquierdo, los segmentos superior, lateral y posterior del lóbulo inferior derecho, y en menor medida las regiones posteriores de ambos lóbulos superiores. No se identifican nódulos sospechosos. Superficies pleurales y pericardio sin alteraciones. Corazón de tamaño normal. Grandes vasos mediastínicos de trayecto y calibre normales. Catéter venoso subclavio derecho con extremo distal en vena cava superior, sin cambios. No se observa adenopatías mediastínicas. Esqueleto torácico sin lesiones traumáticas ni destructivas.
Impresión diagnóstica: Condensaciones-atelectasias en ambos pulmones, de predominio bibasal, no visibles en exámenes previos. Resto del estudio sin cambios con respecto a estudio previo.